Informe de TC de tórax

Hallazgos:
Vía aérea principal permeable con secreciones traqueobronquiales y engrosamiento de pared. Tráquea en vaina de sable. Engrosamiento peribronquial de predominio en lóbulos inferiores. Enfisema centrolobulillar mayor en la regiones medias y superiores. Persisten nódulos pulmonares en lóbulos superiores descritos en examen anterior (imágenes 16, 17 y 38), sin cambios significativos. Ha aparecido un nódulo de 3 mm en segmento basal lateral del lóbulo inferior derecho (imagen 77). Pequeñas opacidades nodulares peribronquiales en el segmento superior del lóbulo inferior izquierdo. Granuloma calcificado en segmento basal lateral del lóbulo inferior derecho, sin cambios. Atelectasia subsegmentaria basal izquierda. Superficies pleurales sin alteraciones. Corazón de tamaño normal. Pericardio sin alteraciones. Aorta ascendente levemente aumentada de calibre, mide hasta 41 mm. Aorta descendente mide 32 mm. Tronco de la arteria pulmonar dilatado, mide 32 mm. Placas de ateroma calcificadas aórticas y en arterias coronarias. No se observan linfonodos mediastínicos o hiliares aumentados de tamaño. Quiste renal izquierdo. Esqueleto torácico sin evidencias de lesiones infiltrativas.

Impresión:
Nódulos pulmonares descritos en estudio previo, sin cambios. Opacidades nodulares peribronquiales en el lóbulo superior izquierdo de aspecto inflamatorio. Aparición de un pequeño nódulo pulmonar basal derecho, que podría también ser de origen inflamatorio. Enfisema pulmonar Aterosclerosis aórtica y coronaria. Leve dilatación de la arterias pulmonar y aorta ascendente.